TC de tórax

Hallazgos:
Se obtiene adecuado contraste de la arteria pulmonar, la cual mide 22 mm previo a su bifurcación. No se identifican defectos de llene a este nivel ni tampoco de sus ramas principales y segmentarias. Corazón de adecuado tamaño. Aorta de trayecto y calibre habitual. Adenopatías hiliares bilaterales, de hasta 13 mm a derecha. Árbol traqueobronquial principal permeable. Finas bandas atelectásicas bibasales. Enfisema y quistes aislados en forma bilateral. Pequeño nódulo de 5 mm ubicado en el lóbulo medio.

Impresión diagnóstica:
Examen negativo para tromboembolismo pulmonar. Pequeño nódulo en el lóbulo medio, que si clínicamente se justifica se sugiere controlar en 6 meses. Adenopatías hiliares.